TOMOGRAFÍA COMPUTADA DE TÓRAX

HALLAZGOS:
Examen con buena opacificación de la arteria pulmonar y sus ramas, sin embargo, en espiración y con artefacto de movimiento respiratorio, mayor hacia las bases, lo que limita la calidad de estudio. No se observa defectos de llenado sugerentes de trombos. Tronco de la arteria pulmonar de 33 mm de diámetro. Cámaras cardiacas de tamaño conservado, con relación VD/VI < 1. Linfonodos hiliares y paratraqueal inferior izquierdo de 9 mm. Superficies pleurales y pericardio sin alteraciones. Árbol traqueo-bronquial principal permeable. Foco de condensación que compromete el segmento basal lateral y, en menor medida, basal anteromedial del lóbulo inferior izquierdo, de base pleural. No se observan nódulos sospechosos. Esqueleto torácico sin lesiones agresivas. Hernia hiatal por deslizamiento. Cálculos calcificados en el lumen vesicular.

IMPRESIÓN DIAGNÓSTICA:
Sin evidencias de tromboembolia pulmonar. Foco de condensación en el LII. Dilatación de la arteria pulmonar. Colelitiasis. Hernia hiatal.